Descripción de hallazgos: Vía aérea principal permeable, de calibre y grosor parietal normales. No se observa focos de condensación ni nódulos pulmonares. Tampoco derrame pleural. Grandes vasos mediastínicos permeables y de calibre normal. Corazón de tamaño normal. Leve cantidad líquido en el receso pericárdico superior con prolongación hacia los troncos supraaórticos. No se identifican adenopatías según criterio tamaño. Sin lesiones óseas de carácter agresivo.
Impresión: Sin hallazgos patológicos.